TOMOGRAFÍA COMPUTADA DE TÓRAX

HALLAZGOS:
Vía aérea principal permeable, con algunas secreciones en la tráquea distal. Nódulo sólido descrito en el segmento apical del LSD, sin variaciones significativas. Han disminuido las áreas de relleno alveolar bilaterales, especialmente en los lóbulos superiores, persistiendo densidades mal definidas en vidrio esmerilado y áreas de relleno alveolar en los segmentos superiores de los lóbulos inferiores. Ha desaparecido el derrame pleural descrito en estudio anterior y se ha hecho evidente enfisema de predominio centrolobulillar. Superficie pleural y pericardio sin alteraciones. Corazón de tamaño aumentado. Linfonodos mediastínicos de similar tamaño. El resto del examen no muestra cambios significativos para consignar.

IMPRESIÓN:
Disminución del compromiso alveolar bilateral según lo descrito y resolución del derrame pleural bilateral. Resto del examen sin cambios significativos.